Hallazgos:
Examen técnicamente adecuado, con buena opacificación de la arteria pulmonar y sus ramas. No se observan defectos de llene en el árbol arterial pulmonar compatibles con trombos. Tronco de la arteria pulmonar de 27 mm de diámetro. Cámaras cardiacas de tamaño conservado, con relación VD/VI < 1. Grandes vasos mediastínicos sin alteraciones, arteria subclavia derecha aberrante como variante anatómica. Ateromatosis aortico-coronaria mixta. Linfonodos paratraqueales inferior derecho e izquierdo aumentados de tamaño de 16 y 15 mm respectivamente, linfonodo prevascular de 10 mm de diámetro. No se identifica derrame pleural. Pericardio sin alteraciones. Árbol traqueo-bronquial principal permeable. Engrosamiento bronquial difuso leve. Pulmones adecuadamente hipoinsuflados. Con extensa y difusas condensaciones y vidrio esmerilado bilateral, que compromete todo los lóbulos pulmonares, con predominio hacia los lóbulos inferiores. La cual es significativamente más extensa y de mayor densidad que estudio previo. Se identifica colección hemática entre los pectorales mayor y menor izquierdos bilobulada, de aproximadamente 74 x 41 x 30 mm en sus diámetros longitudinal, anteroposterior y transversal respectivamente. La cual posee un nivel hematocrito y signos sugerentes de sangrado activo, que impresiona depender de la arteria torácica lateral izquierda. Esqueleto torácico sin lesiones traumáticas ni destructivas evidentes. Cálculo de 25 mm en la vesícula biliar. Calcificación en suprarrenal izquierda, de aspecto secuelar.

Impresión:
Sangrado activo en espesor de musculo pectoral izquierdo con hematoma intramuscular.. Extensa neumonía multifocal y bilateral, con hallazgos altamente sugerentes de sugerente de CoVID-19, la cual ha progresado significativamente respecto estudio previo. No se identifica hallazgos sugerentes de tromboembolismo pulmonar. Adenopatías paratraqueales y prevascular. Ateromatosis aorto-coronaria. Colecistolitiasis. Examen sin evidencias de